INFORME DE TC DE TÓRAX

DESCRIPCIÓN DE HALLAZGOS:
Árbol tráqueo-bronquial principal permeable. Campos pulmonares sin imágenes de condensación ni nódulos sospechosos. Grandes vasos mediastínicos de trayecto y calibre normal. No se observa linfonodos mediastínicos aumentados de tamaño. No se observa derrame pleural. Corazón de tamaño normal. No se aprecia derrame pericárdico. Pequeña imagen esclerótica en el cuerpo vertebral T10, sugerente de foco de enostosis. Sin lesiones destructivas en el esqueleto torácico.

IMPRESIÓN:
Control de Ca testicular, sin evidencias de diseminación torácica.